Tomografía computada de tórax

Descripción de hallazgos:
Flap de disección aórtica que se extiende desde el istmo hasta el nivel del origen de la arteria mesentérica superior. Punto de entrada se encuentra aproximadamente a 3,8 cm distal al origen de la arteria subclavia izquierda, con un punto de reentrada a nivel del origen de la arteria mesentérica superior. El lumen verdadero muestra un diámetro mínimo de aproximadamente 1,2 cm. Diámetro máximo de la aorta es de 4,5 cm a nivel de la aorta descendente torácica. Pequeño trombo mural en la periferia del lumen falso en la aorta descendente torácica, dicho lumen presenta algunos segmentos en que se subdivide por un fino flap incompleto. Tronco celiaco, arteria mesentérica superior y arterias renales se originan del lumen verdadero. Calcificaciones parietales de la aorta descendente abdominal y primera porción de la arteria mesentérica superior, con algunas placas hipodensas no determinan estenosis significativa del calibre del lumen. Arteria pulmonar de calibre normal. Corazón de tamaño normal, con calcificaciones parietales en arterias coronarias. Vía aérea principal permeable. No se observa imágenes de condensación. Persisten algunos nódulos pulmonares bilaterales, los mayores de 4 mm en el segmento posterior del lóbulo superior derecho y de 7 mm en el segmento lingular inferior, sin cambios respecto a examen de Marzo del 2012. Linfonodos mediastínicos e hiliares de tamaño normal. No se observa derrame pleural ni neumotórax.

Impresión diagnóstica:
Control de disección aórtica tipo B de Stanford, sin variaciones significativas respecto a estudios previos. Nódulos pulmonares bilaterales de naturaleza indeterminada, estables en tamaño. Ateromatosis cálcica aórtica, de arteria mesentérica superior y de arterias coronarias.